HALLAZGOS: Tubo endotraqueal bien posicionado. Tráquea y bronquios principales permeables, dilatados, con alguna secreciones en su interior. Bronquios distales engrosados, con impactaciones mucosas. Enfisema paraseptal sustancial y centroacinar avanzado destructivo bilateral. Focos de vidrio esmerilado peribroncovasculares en la región apical del lóbulo superior derecho, en el lóbulo medio, lóbulos inferiores y en la língula. No se observa condensaciones ni nódulos sospechosos. Derrame plural leve derecho y laminar izquierdo. Corazón con aumento de tamaño y del grosor parietal del ventrículo izquierdo. No se aprecia derrame pericárdico. Calcificaciones en arterias coronarias. Linfonodos mediastínicos de tamaño normal. Catéteres venosos centrales yugulares derecho e izquierdo, ambos con extremo distal en la vena cava superior. Grandes vasos mediastínicos de calibre conservado, permeables. Calcificaciones parietales aórticas. Dilatación de arterias bronquiales desde aorta descendente proximal. Sonda enteral con extremo distal en estómago. Secuelas de fracturas costales anteriores derechas. Fractura de la plataforma superior de L1.
IMPRESIÓN: Enfisema pulmonar avanzado. Vidrio esmerilado multifocal que podría corresponder a focos inflamatorio-infecciosos. Mínimo derrame pleural. Dilatación e hipertrofia ventricular izquierda. Ateromatosis aortocoronaria. Dilatación de arterias bronquiales.